HALLAZGOS: Examen técnicamente adecuado, con buena opacificación de la arteria pulmonar y sus ramas. No se observan defectos de llene en el árbol arterial pulmonar compatibles con trombos. Tronco de la arteria pulmonar de 25 mm de diámetro. Cámaras cardiacas de tamaño conservado, con relación VD/VI < 1. Pericardio sin alteraciones. Grandes vasos mediastínicos sin alteraciones. No se observan linfonodos mediastínicos aumentados de tamaño. No se observa derrame pleural. Árbol traqueo-bronquial principal permeable. Atelectasias bibasales subsegmentarias. No se identifica imágenes de condensación ni nódulos sospechosos. Esqueleto torácico sin lesiones traumáticas ni infiltrativas evidentes. Aumento de volumen del lóbulo tiroideo derecho que se sugiere estudiar dirigidamente de forma diferida con ultrasonido.
IMPRESIÓN: Examen sin evidencias de tromboembolismo pulmonar.